Tomografía computada de tórax

Hallazgos:
Árbol traqueo bronquial principal permeable. Grandes vasos mediastínicos de trayecto y calibre normal. Aparente defecto de llene de medio de contraste en el tercio proximal de la arteria carótida común izquierda que impresiona dado por artefactos secundario a alta densidad de contraste en el tronco braquicefálico. No se observan imágenes de condenación ni nódulos. No se aprecia derrame pleural. No se observan linfonodos mediastínicos aumentados de tamaño. Corazón de tamaño normal. Adenopatía axilar izquierda de 13 mm con centro hipodenso.

Impresión:
Adenopatía axilar izquierda sin cambios.